TC DE TÓRAX
HALLAZGOS: Examen técnicamente adecuado, con buena opacificación de la arteria pulmonar y sus ramas. No se observa defectos de llene en el árbol arterial pulmonar compatibles con trombos. Tronco de la arteria pulmonar de 22 mm de diámetro. Cámaras cardiacas de tamaño conservado, con relación VD/VI < 1. Aorta de calibre normal. Escasas calcificaciones parietales aórticas y arterias coronarias. No se observa linfonodos mediastínicos aumentados de tamaño. Superficies pleurales y pericardio sin alteraciones. Árbol traqueo-bronquial principal permeable. Pulmones adecuadamente insuflados, sin imágenes de condensación ni nódulos pecho vasos. Pequeños nódulos periféricos en los lóbulos superiores, menores de 4 mm. Leve enfisema centrolobulillar. Banda atelectásica basal derecha. Esqueleto torácico sin lesiones destructivas. Foco de enostosis costal izquierda, todo Pequeña hernia hiatal por deslizamiento.
IMPRESIÓN DIAGNÓSTICA: Examen sin evidencias de tromboembolismo pulmonar. Leve enfisema pulmonar. Ateromatosis aortocoronaria. Pequeña hernia hiatal.